Hallazgos:
Árbol tráqueo-bronquial principal permeable. Grandes vasos mediastínicos de trayecto y calibre normal. Opacidades reticulares en tercio posterior de ambos campos pulmonares sugerente de fenómenos hipoventilatorios, asociado a bandas de aspecto atelectásico bibasales. No se observan focos de condensación ni nódulos mayores a 4 mm. No se observa derrame pleural. No se observa linfonodos mediastínicos aumentados de tamaño. Corazón de tamaño normal. En ventana ósea no se observan lesiones traumáticas.

Impresión:
Examen sin hallazgos patológicos.